INFORME DE TC DE TÓRAX

HALLAZGOS:
Tubo traqueal bien posicionado. Bronquios permeables. Leve a moderado derrame pleural bilateral, con densidad homogénea, en rango líquido, con signos de tabicación particularmente en el hemitórax izquierdo. No se observa engrosamiento destacado de las hojas pleurales Condensación y disminución de volumen en ambos lóbulos inferiores asociado al derrame . En el resto del parénquima pulmonar se visualizan algunas imágenes nodulares de distribución peribronquial que pueden estar en relación con cambios inflamatorios. Grandes vasos mediastínicos y corazón sin cambios. Linfonodos mediastínicos e hiliares aumentados de tamaño, también sin variaciones significativas. No se observan lesiones óseas destructivas.

IMPRESIÓN:
Derrame pleural bilateral con signos de tabicación especialmente a izquierda. Condensación y atelectasia pulmonar en lóbulos inferiores. Opacidades nodulares peribronquiales que sugieren cambios inflamatorios pulmonares. Adenopatías mediastínicas.